Descripción de hallazgos: No se observan defectos de llene en el árbol arterial pulmonar compatibles con trombos. Tronco de la arteria pulmonar de 25 mm de diámetro. Cámaras cardiacas de tamaño conservado, con relación VD/VI < 1. Pericardio sin alteraciones. Grandes vasos mediastínicos sin alteraciones. Árbol traqueobronquial principal permeable. Bronquios de pared levemente engrosada, con algunas dilataciones cilíndricas. Bronquilectasias en segmento anterior del LSD, impresiona secuelar. Esófago con contenido hidroaéreo. Parénquima pulmonar sin imágenes de condensación ni nódulos mayores a 6 mm. Imágenes reticulares con leve engrosamiento septal en las porciones declive. Algunas opacidades en vidrio esmerilado posiblemente por hipoventilación. Neumatoceles en LM y en el segmento basal anteromedial del LII, el mayor de 16 mm. No se aprecia derrame pleural. No se observa linfonodos mediastínicos aumentados de tamaño. No se aprecia lesiones óseas traumáticas ni destructivas.
Impresión: Neumatoceles, bronquictasias y bronquiolectasias posiblemente secuelares. Engrosamiento bronquial inespecífico.